TOMOGRAFÍA COMPUTADA DE TÓRAX
DESCRIPCIÓN DE HALLAZGOS: Árbol traqueo-bronquial principal permeable. Pulmones adecuadamente insuflados, sin imágenes de condensación. Numerosas opacidades centrolobulillares en ambos lóbulos superiores. Dos imágenes aisladas de enfisema centrolobulillar en el LM y LII. En el LSD se observan un par de nódulos de 3 y 4 mm, de etiología indeterminada. Superficies pleurales y pericardio sin alteraciones. Corazón de tamaño normal. Grandes vasos mediastínicos de trayecto y calibre normales. Algunas placas ateromatosas cálcicas en arco aórtico y vasos supraórticos. Linfonodos mediastínicos de hasta 10 mm. Esqueleto torácico sin lesiones.
IMPRESIÓN: Opacidades centrolobulillares compatibles con Bronquiolitis respiratoria asociada al hábito tabaquico. Pequeños nódulos pulmonares de aspecto indeterminado.